Descripción de hallazgos:
Vía aérea central principal permeable. Numerosas opacidades periféricas en vidrio esmerilado en todos los lóbulos pulmonares, con un foco de condensación y vidrio esmerilado de mayor tamaño en el lóbulo inferior izquierdo. Algunas opacidades en vidrio esmerilado presentan una morfología algo redondeada. Leve enfisema centroacinar y paraseptal, con algunos quistes enfisematosos de hasta 14 mm. Corazón de tamaño normal. Pericardio fino, sin derrame significativo. Superficies pleurales sin alteraciones. Grandes vasos mediastínicos de calibre conservado. Tronco de la arteria pulmonar de 24 mm. Calcificaciones parietales en el arco aórtico y en origen de arteria subclavia derecha. Linfonodos mediastínicos menores de 10 mm. Adenopatías axilares bilaterales y cervicales bajas de hasta 15 mm y 14 mm respectivamente. Cambios degenerativos en columna torácica. No identifico lesiones agresivas evidentes. Hernia hiatal por deslizamiento. En segmentos visibles del abdomen se identifican pequeños cálculos calcificados en la vesícula biliar.

Impresión:
Hallazgos altamente sospechosos de neumonía Covid 19. Leve enfisema pulmonar. Adenopatías axilares y cervicales bajas indeterminadas. Considerar evaluar una vez resuelto el cuadro actual. Ateromatosis aórtica y de vasos supraaórticos. Hernia hiatal. Colecistolitiasis.